TOMOGRAFÍA COMPUTADA DE TÓRAX
HALLAZGOS: Árbol traqueo bronquial principal permeable. No se observa imágenes de condensación, ni nódulos mayores de 4 mm. Superficie pleurales y pericardio sin alteraciones. Corazón de tamaño normal. Grandes vasos mediastínicos de calibre normal. Reservorio de quimioterapia en tejido celular subcutáneo y supraclavicular izquierdo con extremo distal en vena innominada. No se observa linfonodos mediastínicos, supraclaviculares ni axilares mayores de 10 mm. Esqueleto torácico sin lesiones destructivas.
IMPRESIÓN: Sin evidencias de diseminación intratorácica.